Informe de TC de tórax

Hallazgos:
Árbol traqueo-bronquial permeable. No se observan focos de condensación. Tenue opacidad pulmonar bilateral en vidrio esmerilado periférico de predominio basal, que no ha variado significativamente. Nódulo sólido de 5mm en el segmento basal posterior del lóbulo inferior izquierdo (imagen 132). Nódulo ovalado en el lóbulo inferior derecho (imagen 198) con características de linfonodo típico. Nódulo de 3 mm en lóbulo superior derecho (imagen 82). Los nódulos descritos no han variado y no observo nuevos nódulos. Superficies pleurales y pericardio sin alteraciones. Corazón de tamaño normal. Ateromatosis coronaria. Grandes vasos mediastínicos de calibre conservado. Ateromatosis aórtica. Se mantiene oclusión de la arteria subclavia izquierda y de puente extra anatómico subclavio subclavio en su origen , flujo a distal reverso desde arteria vertebral izquierda. Reservorio de quimioterapia pectoral derecho. No aprecio linfonodos mediastínicos o hiliares aumentados de tamaño. Nódulo tiroideo derecho sin cambios. Esqueleto torácico sin lesiones de aspecto agresivo. Espondilosis dorsal.

Impresión diagnóstica:
Estabilidad de pequeños nódulos pulmonares inespecíficos. Oclusión de arteria subclavia izquierda con flujo colateral efectivo. Nódulo tiroideo derecho. Ateromatosis aortocoronaria.